Tomografía computada de tórax

Antecedentes clínicos:
Cáncer testicular operado, seminoma, control. Se compara con examen de junio de 2018.

Descripción de hallazgos:
Vía aérea principal permeable. No se observa focos de condensación ni nódulos pulmonares. Bandas atelectásicas en lóbulo medio y língula. Grandes vasos mediastínicos permeables y de calibre normal. Pequeño nódulo hipodenso tiroideo izquierdo. Corazón de tamaño normal. Calcificaciones en arterias coronarias. No se observa derrame pericárdico. Linfonodos mediastínicos normales. No se observa derrame pleural. Leve disminución de altura de cuerpos vertebrales dorsales inferiores y nódulos de Schmörl dorsales multisegmentarios.

Impresión:
Sin evidencia de diseminación secundaria. Ateromatosis coronaria.